HALLAZGOS:
Vía aérea principal permeable, con algunas secreciones en el bronquio del lóbulo superior izquierdo. No se observa focos de condensación ni nódulos pulmonares sospechosos. Leve enfisema pulmonar paraseptal. No se observa derrame pleural. Superficie pleural lisa. Grandes vasos mediastínicos permeables y de calibre normal. Algunas placas de ateroma hipodensas aórticas. Corazón de tamaño normal. No se observa derrame pericárdico. Linfonodos mediastínicos no mayores de 10 mm. Esqueleto torácico sin lesiones infiltrativas. Secuelas traumáticas en el tercio proximal de la clavícula derecha. Disminución de altura cuerpos vertebrales cervicales inferiores.

IMPRESIÓN:
Leve enfisema pulmonar. Ateromatosis aórtica.